Antecedentes clínicos: Neoplasia de colon. Control.
Hallazgos: Vía aérea permeable. No se observan focos de condensación o nódulos sospechosos. Enfisema pulmonar de predominio centrolobulillar moderado. Bandas parenquimatosas residuales en la base derecha. No se observa derrame pleural. Aorta de trayecto y calibre conservado. Placas de ateroma en la pared aórtica. Arteria pulmonar de calibre normal. Corazón de tamaño normal. Linfonodos hiliares y mediastínicos sin alteraciones. Esófago de grosor conservado. Pequeño nódulo tiroideo derecho de 7 mm. Estructura ósea sin lesiones destructivas o infiltrativas.
Impresión diagnóstica: Examen sin hallazgos sugerentes de diseminación torácica. Enfisema pulmonar.